Tomografía computada de tórax

Hallazgos:
Árbol traqueo-bronquial principal permeable. Bandas pleuroparenquimatosas apicales, de aspecto residual. Mínimo enfisema paraseptal. No se observan imágenes de condensación. Pequeño nódulo sólido pulmonar de 4 mm en el segmento basal lateral del lóbulo inferior derecho (imagen 218), sin cambios. Atelectasia lineal en el lóbulo superior derecho. Superficies pleurales y pericardio sin alteraciones. Corazón de tamaño normal. Grandes vasos mediastínicos de trayecto y calibre normales. No se observan linfonodos mediastínicos aumentados de tamaño. Esqueleto torácico sin lesiones traumáticas ni infiltrativas evidentes. Nódulo tiroideo izquierdo de aspecto inferior de 19 x 18 mm, que genera disminución del lumen esofágico. Hernia hiatal por deslizamiento.

Impresión diagnóstica:
Examen sin hallazgos sugerentes de diseminación torácica. Pequeño nódulo pulmonar indeterminado, estable. Hernia hiatal.